Informe de TC de tórax

Descripción de hallazgos:
Árbol tráqueo-bronquial principal permeable. A derecha a nivel del bronquio intermedio y antes de su bifurcación a ramas para el lóbulo medio y el inferior, se observa un cuerpo extraño de densidad metálica cuyo extremo proximal se observa dentro de la mucosa.. Grandes vasos mediastínicos de trayecto y calibre normal. Pulmones bien insuflados, sin imágenes de condensación ni nódulos. No se observa derrame pleural. No se observa linfonodos mediastínicos aumentados de tamaño. Corazón de tamaño normal. Hígado de forma y tamaño normal, con aumento de su densidad.

Impresión:
Cuerpo extraño en bronquio intermedio derecho. Aumento de la densidad hepática. Correlacionar con antecedentes clínicos.